ANTECEDENTES CLÍNICOS: Obs hematoma intramural aórtico.
HALLAZGOS: Ateromatosis aórtica principalmente en el cayado y aorta descendente. Dilatación aneurismática sacular de la aorta descendente con diámetro máximo de 50 mm. El aneurisma mide 5,5 cm en el plano cefalocaudal y presenta una boca ancha de 3,7 cm. No se observan signos sugerentes de rotura. El anillo valvular aórtico mide 22 mm y la región sinusal 34 mm. La aorta ascendente mide 32 mm y el cayado 29 mm. Arteria pulmonar de calibre conservado. Corazón con prominencia de las aurículas. No se observan adenopatías mediastínicas o hiliares. Pericardio sin alteraciones. Tráquea y bronquios permeables. No se observan focos de condensación o nódulos sospechosos. No se observa derrame pleural
IMPRESIÓN DIAGNÓSTICA: Aterosclerosis aórtica. Aneurisma sacular de aorta descendente, sin signos de complicación.